TC de tórax

Descripción de hallazgos:
Artefactos de movimiento respiratorio. Árbol traqueo-bronquial principal permeable. Pulmones sin imágenes de condensación. Nódulo de 3 mm en el segmento apical del LSD (imagen 25). Nódulo de 5 mm, parcialmente calcificado en el segmento anterior del LSD (imagen 38). Nódulo de 3 mm en el lóbulo medio (imagen 75). Otros pequeños nódulos derechos menores de 3 mm. Opacidad pulmonar focal de 11 mm en el segmento medial del lóbulo medio (imagen 73). Bronquiolectasias aisladas en la periferia del lóbulo medio y en los segmentos basales posteriores de lóbulos inferiores asociadas a alguna bandas parenquimatosas, de aspecto fibrótico. Otros nódulos calcificados de hasta 3 mm, benignos. Superficies pleurales y pericardio sin alteraciones. Corazón de tamaño conservado. Grandes vasos mediastínicos de trayecto y calibre normales. Ateromatosis aórtica, de arterias coronarias y en el plano valvular mitral y aórtico. Adenopatías axilares derechas de hasta 15 mm. Linfonodo calcificado hiliar derecho. Masa mamaria derecha sólida de contornos lobulados, que contacta el plano cutáneo, de 45 x 25 mm. Esqueleto torácico sin lesiones traumáticas ni infiltrativas evidentes. Pequeñas hernias diafragmáticas posteriores con contenido adiposo.

Impresión:
Masa mamaria derecha de aspecto neoplásico asociada a adenopatías axilares ipsilaterales. Nódulos pulmonares derechos de naturaleza indeterminada. Ateromatosis aórtica y de arterias coronarias.